Tomografía computada de tórax
Hallazgos: Tráquea y bronquios principales permeables. Estructuras vasculares mediastínicas de trayecto y calibre normales. No se observa linfonodos mediastínicos aumentado de tamaño. Corazón de tamaño normal. Derrame pericárdico laminar. Nódulo sólido de 6 mm en el segmento basal anteromedial del LII. Superficie pleural lisa.
Impresión diagnóstica: Nódulo solido de naturaleza indeterminada en el LII.